Tomografía computada de tórax

Descripción de hallazgos:
Árbol traqueo-bronquial principal permeable. Algunas bronquiectasias quísticas en el segmento basal posterior del lóbulo inferior izquierdo con presencia de bronquiolitos. Bilateralmente se observa retículo fino, engrosamiento septal perilobulillar y bronquiolectasias por tracción. Estos cambios predominan en la periferia del pulmón y en los segmentos basales y posteriores; algunos focos de atenuación en vidrio esmerilado con distribución parchada, con algunos focos peribroncovasculares y otros periféricos del lóbulo inferior derecho. Mínimo enfisema pulmonar. No se observa nódulos pulmonares de carácter sospechoso. Leve engrosamiento pleural apical bilateral. Corazón aumentado de tamaño. Pericardio sin alteraciones. Ateromatosis coronaria. Grandes vasos mediastínicos de trayecto y calibre normales. Ateromatosis marginal de la aorta. No se observa linfonodos mediastínicos aumentados de tamaño. Esqueleto torácico sin lesiones óseas traumáticas ni destructivas. Nódulos tiroideos bilaterales.

Impresión:
Enfermedad pulmonar difusa con elementos de fibrosis, de patrón indeterminado. Mínimo enfisema pulmonar. Ateromatosis aórtica y coronaria. Nódulos tiroideos bilaterales. Bronquiectasias en el lóbulo inferior izquierdo.